INFORME DE TC DE TÓRAX
DESCRIPCIÓN DE HALLAZGOS: En el territorio vascular pulmonar no se observan defectos de llene que sugieran tromboembolismo. El tronco de la arteria pulmonar es de calibre normal y la relación ventrículo derecho- ventrículo izquierdo es menor de 1. En el lóbulo inferior izquierdo se observa un área de ocupación del espacio aéreo de morfología nodular que mide 2,8 x 2,2 cm. de diámetro, que capta contraste endovenoso, que se asocia a incurvación de estructuras bronco vasculares, y dado que se observa moderado engrosamiento pleural adyacente a esta alteración impresiona corresponder a una atelectasia redonda. Leve hidroneumotórax izquierdo y engrosamiento de la pleura adyacente. El tejido adiposo extra pleural alcanza un grosor significativo de hasta 1,5 cm. En el lóbulo superior derecho se observa un foco de ocupación del espacio aéreo de ubicación periférica con broncograma que puede corresponder a una neumonia. Pequeño foco de relleno alveolar peribronquial en el lóbulo superior derecho. No se observan nódulos pulmonares mayores de 3 mm. Grandes vasos de calibre normal. Ateromatosis aórtica. No se observa linfonodos mediastínicos aumentados de tamaño. Glándulas suprarrenales normales.
IMPRESIÓN DIAGNÓSTICA: No se observan signos de tromboembolismo pulmonar. Opacidad de morfología nodular en el lóbulo inferior izquierdo con aspecto de una atelectasia redonda. Leve hidroneumotórax izquierdo. Foco de condensación en el lóbulo superior izquierdo que puede corresponder a una neumonia. Ateromatosis aórtica.